Hallazgos: Cambios postquirúrgicos de reemplazo de aorta ascendente y de la raíz, con prótesis permeable, sin imágenes de trombosis, pseudoaneurismas ni filtración del medio de contraste en relación a los sitios de anastomosis. Pliegue de la prótesis tubular que se proyecta al lumen vascular en su tercio proximal, sin traducción patológica. Restantes segmentos de aorta torácica de calibre normal, sin signos de disección, hematomas intramurales ni estenosis significativas. Escasa cantidad de líquido periaórtico, esperable al tiempo postquirúrgico de referencia. Origen permeable de los puentes coronarios. Placas ateromatosas en vasos coronarios, identificando una placa mixta con un área hipodensa en el tercio proximal de la DA. Troncos supraaórticos permeables, marcadamente elongados y con ateromatosis mixta. Origen conjunto del tronco arterioso y de la AC común izquierda. Medidas de la aorta: Segmento Medida (mm) Anillo valvular aórtico 25 x 21 Porción sinusal 34 x 32 x 32 Unión sino-tubular 24 x 26 Aorta ascendente proximal 35 Aorta ascendente distal 34 Arco aórtico transverso 36 Arco aórtico distal 29 Aorta descendente 27 Tronco de la arteria pulmonar de 30 mm de diámetro. Corazón de tamaño normal. Adenopatías paratraqueales inferiores derechas de hasta 11 mm. Superficies pleurales y pericardio sin alteraciones. Árbol traqueo-bronquial principal permeable. En el segmento anterior del lóbulo superior derecho se identifica una condensación nodular peribroncovascular algo aplanada, de 26 mm de diámetro axial máximo, que determina leve retracción del parénquima adyacente y asocia algunos nódulos satélites. Además se observan otros nódulos en el segmento superior del lóbulo inferior derecho y en el segmento apicoposterior de lóbulo superior izquierdo, algunos parcialmente calcificados. Engrosamientos pleuroapicales bilaterales, parcialmente calcificados, mayores a izquierda y asociados a disminución de volumen, de aspecto cicatricial. Leve enfisema centrolobulillar y paraseptal. Patrón de atenuación no homogénea del parénquima pulmonar. Esqueleto torácico sin lesiones traumáticas ni destructivas. Suturas de esternotomía en línea media, con adecuado afrontamiento esternal. Hernia hiatal de 7 cm, que contiene el fondo gástrico y tejido adiposo. Aerobilia en segmentos hepáticos izquierdos y leve dilatación de la vía biliar extrahepática, que mide hasta 8 mm en colédoco. Colecistectomizada.
Impresión: Control de reemplazo de aorta ascendente y de la raíz, sin signos de complicación. Ateromatosis aórtica, coronaria y supra aórtica, con una placa hipodensa en descendente anterior. Considerar evaluar de forma dirigida. Foco de condensación nodular en el lóbulo superior derecho, con algunos nódulos satélites, de naturaleza indeterminada, que se sugiere controlar. Enfisema pulmonar leve. Hernia hiatal. Aerobilia.